Tomografía computada de tórax
Hallazgos: Arbol tráqueo bronquial principal permeable. Pulmones adecuadamente insuflados, sin imágenes de condensación ni nódulos. Superficies pleurales lisas, sin derrame pleural. Grandes vasos mediastínicos de trayecto y calibre conservado, permeables. Corazón de tamaño normal. Pericardio sin alteraciones. Linfonodos mediastínicos e hiliares de tamaño conservado, sin alteraciones.
Impresión: Examen sin hallazgos de significado patológico.